Informe de TC de tórax
Descripción de hallazgos: Aorta torácica de calibre y trayecto conservados en todos sus segmentos, con tenue ateromatosis calcificada. Arco aortico con variante de arteria comun izquierda de tronco comun con tronco bracioqefalico derecho. No se identifica imágenes sugerentes de disección, hematoma ni úlceras. Tronco de la arteria pulmonar mide 24 mm de diámetro. Corazón de tamaño normal. Linfonodos mediastínicos de tamaño normal. Superficies pleurales y pericardio sin alteraciones. Árbol traqueo-bronquial principal permeable. Pulmones adecuadamente insuflados, sin imágenes de condensación ni nódulos sospechosos mayores de 6 mm. Esqueleto torácico sin lesiones infiltrativas evidentes.
Impresión: Ateromatosis aortortica. Variante anatomica descrita.